TC de tórax

Hallazgos:
Vía aérea central permeable. Leve engrosamiento difuso de las paredes bronquiales. Tapones mucosos subsegmentarios. Engrosamiento septal liso bilateral en lóbulos superiores. Tenues opacidades en vidrio esmerilado peribroncovasculares. Al menos doce nódulos sólidos bilaterales de distribución aleatoria, los de mayor tamaño de 6 mm apicoposteiror izquierdo (imagen 105) y 5 mm apical derecho (imagen 66). Nódulos en vidrio esmerilado centrolobulillares pequeños de predominio en lóbulos superiores. Calcificaciones dendriformes bilaterales aisladas. Quiste aéreo de 11 mm en LSI. Severo derrame pleural derecho libre y de densidad líquida, que determina atelectasia pasiva casi completa del LID y parcial del LM y LSD. Derrame pleural laminar izquierdo. Cardiomegalia global, de predominio biauricular. Válvula protésica tricuspídea. Electrodos epicárdicos. Calcificaciones y stent coronarios. Tronco de la arteria pulmonar mide 32 mm. Restantes grandes vasos mediastínicos de calibre normal. Restos de catéteres en vena cava, innominada y subclavia izquierda. Filtro de vena cava inferior parcialmente visible. Adenopatía de 5 mm en cadena mamaria izquierda. No se observa otras adenopatías mediastínicas. Signos de nefropatía médica. Aumento de volumen mamario izquierdo, asociado a cambios edematosos y engrosamiento del plano dermo-epidérmico, asociado a adenopatías axilares y retropectorales ipsilaterales de hasta 15 mm. No se observa lesiones óseas de aspecto agresivo. Defectos de consolidación en cuerpo esternal de aspecto secuelar postquirúrgico. Secuelas de fracturas costales anteriores bajas bilaterales. Cambios degenerativos multisegmentarios de la columna vertebral.

Impresión:
Marcado aumento de volumen con cambios inflamatorios y engrosamiento dermo-epidérmico de la mama izquierda, asociado a adenopatías axilares, retropectorales y en cadena mamaria ipsilaterales, de aspecto neoplásico. Pequeños nódulos pulmonares bilaterales sugerentes de implantes secundarios. Severo derrame pleural derecho y laminar izquierdo. Signos de congestión intersticial y de bronquiolitis respiratoria. Cardiomegalia global, de predominio biauricular. Dilatación del tronco de la arteria pulmonar sugerente de hipertensión pulmonar. Signos de nefropatía crónica.